HALLAZGOS:
Tráquea y bronquios principales permeables. Múltiples opacidades de relleno alveolar bilateral periférico y peribroncovasculares de predominio en ambos lóbulos superiores. Bronquiectasias varicosas en ambos lóbulos superiores. Atelectasia y bronquiectasias en la língula y el lóbulo medio. Bronquiectasias cilíndricas en ambos lóbulos inferiores, algunas con ocupación por mucosidades asociado a numerosos nódulos centrolobulillares en árbol en brote difusas. Mosaico de perfusión de predominio en los lóbulos inferiores como signo de atrapamiento aéreo. No se observa derrame pleural. Corazón de tamaño normal. Grandes vasos mediastínicos de trayecto y calibre normal. Linfonodos mediastínicos levemente aumentados de tamaño. Se observan algunos linfonodos paratraqueales derechos calcificados. Estructura ósea sin lesiones destructivas.

IMPRESIÓN:
Extensa enfermedad de la vía aérea con bronquiectasias bilaterales, impactación mucosa y signos de bronquiolitis constrictiva, asociado a fibrosis y focos de organización de predominio apical. Podría corresponder a cambios secundarios infección micobacteriana. /addendum 5-Mar-15 Addendum creado por [NOMBRE] Addendum: En el diagnóstico diferencial de compromiso infeccioso puede mencionarse una Aspergilosis Broncopulmonar.